INFORME DE TC DE TÓRAX
HALLAZGOS: Árbol traqueo-bronquial principal permeable. Engrosamiento de las paredes bronquiales en orma difusa. Pulmones sin imágenes de condensación. Bronquiectasias por tracción asociado a retículo intralobulillar y a algunas imágenes de vidrio esmerilado y panalización con distribución preferentemente subpleural y hacia segmentos basales, sin embargo, respeta los senos costofrénicos. Enfisema centrolobulillar y paraseptal, acentuado hacia los segmentos apicales. Nódulo sólido de 5 mm de diámetro en segmento basal posterior de LI (imagen 107). Bandas parenquimatosas bibasales de aspecto atelectásico. Superficies pleurales y pericardio sin alteraciones. Corazón de tamaño normal. Grandes vasos mediastínicos de trayecto y calibre normales. Ateromas calcificados en el arco aórtico, aorta descendente y arteria esplénica. Linfonodos mediastínicos e hiliares aumentados de tamaño, los demayor tamaño corresponden a adenopatía hiliar derecha de 11 mm de diámetro y adenopatía paratraqueal inferior derecha de 13 mm de diámetro. Cambios degenerativos de la columna dorsal. Esqueleto torácico sin lesiones traumáticas ni infiltrativas evidentes.
IMPRESIÓN DIAGNÓSTICA: Enfermedad pulmonar intersticial fibrosa asociado a moderado enfisema. Pequeño nódulo pulmonar izquierdo de naturaleza indeterminada.